Informe de TC de tórax
Hallazgos: Vía aérea principal permeable, de paredes engrosadas, con algunas secreciones en la carina y bronquio fuente derecho. El pulmón derecho ha reexpandido significativamente, persistiendo atelectasia parcial del lóbulo inferior. Algunas opacidades en vidrio esmerilado en el lóbulo medio. Atelectasia redondeada periférica en la língula. Enfisema pulmonar leve a moderado, de predominio centrolobulillar. Algunas densidades lineales pulmonares periféricas, mayores a izquierda. El derrame pleural derecho también ha disminuido significativamente, siendo de cuantía moderada. Tubo pleural con extremo distal en la región posterior del tercio medio del espacio pleural derecho. Leve derrame pleural izquierdo. La pleura presenta engrosamiento difuso liso y leve realce de forma bilateral, mayor a derecha, con algunas calcificaciones lineales, especialmente en las regiones posterobasales. Moderado neumotórax derecho. Grandes vasos mediastínicos permeables y de calibre conservado. La aorta presenta placas ateromatosas parcialmente calcificadas, varias de superficie ulcerada en aorta descendente y en el arco. Corazón de tamaño normal. Calcificaciones coronarias. No se observa derrame pericárdico. Linfonodos mediastínicos de tamaño normal. Tiroides con algunos pequeños nódulos hipodensos bilaterales. Esqueleto torácico sin lesiones destructivas. Hígado pequeño, de bordes romos y contorno nodular. Múltiples cálculos en el lumen vesicular. Ocupación parcial de la vena porta por contenido hipodenso y completa de la vena mesentérica superior.
Impresión: Hidroneumotórax derecho moderado. Leve derrame pleural izquierdo. Signos de enfermedad pleuropulmonar relacionada a asbesto. Atelectasia parcial del lóbulo inferior derecho. Enfisema pulmonar. Ateromatosis aortocoronaria, con placas de aspecto vulnerable aórticas. Signos de daño hepático crónico. Colelitiasis. Trombosis de vena mesentérica superior y trombosis parcial de la vena porta. Se sugiere complementar estudio con tomografía computada de abdomen y pelvis con contraste.